Informe de TC de tórax
Descripción de hallazgos: Árbol traqueo bronquial principal permeable. No se observan imágenes de condensación ni nódulos sospechosos. Finas opacidades nodulares agrupadas en lóbulo superior izquierdo, sugerente de bronquiolitis. Algunas bandas atelectásicas subsegmentarias en língula y lóbulo superior derecho. Opacidades reticulares subpleurales bibasales, limitadas a los lóbulos inferiores, y sin panal. Mínimo enfisema paraseptal paramediastínico bilateral. Algunas imágenes quísticas de paredes finas, la mayor de 14 mm en el segmento superior del lóbulo inferior derecho. Superficie pleural y pericardio sin alteraciones. Corazón de tamaño normal. Grandes vasos mediastínicos de trayecto y calibre normales. Placa calcificada en el origen de la arteria subclavia derecha. No se identifican linfonodos mediastínicos mayores de 10 mm. Anastomosis esófago enteral término lateral, sin alteraciones evidentes. Esqueleto torácico sin lesiones traumáticas ni infiltrativas evidentes. Espondilosis dorsal multisegmentaria.
Impresión diagnóstica: Examen sin evidencias de diseminación torácica. Enfisema pulmonar leve, pequeño foco de bronquiolitis en lóbulo superior izquierdo. Alteración pulmonar intersticial leve sin caracteres de especificidad.